Antecedentes clínicos:
Disnea en estudio. Obs silicosis.

Descripción de hallazgos:
Tráquea y bronquios permeables. Grandes masas en los lóbulos superiores que se extienden desde la periferia a las regiones hiliares, a derecha de 9,8 x 6 cm la izquierda de 7,3 por 4,1 cm. También se observan masas de menor tamaño en los lóbulos inferiores, una de ellas a derecha con extensa excavación. Esta última mide 4,7 x 4,8 cm. Las masa descritas presentan densidad cálcica de hasta 140 UH. La lesión del lóbulo superior derecho presente extensa necrosis así como también parte de la lesión en el lóbulo inferior que es la de menor tamaño. Estas masas se asocian a pequeños nódulos, nódulos centrolobulillares en vidrio esmerilado y extenso aumento atenuación en vidrio esmerilado parcheado, mayor en la regiones medias y superiores. No se observa derrame o engrosamiento pleural. Aorta torácica y arteria pulmonar de calibre conservado. Corazón de tamaño normal. Linfonodos mediastínicos e hiliares con densidad cálcica. Linfonodos cervicales inferiores y axilares normales. Estructura ósea sin lesiones destructivas o infiltrativas. Granulomas esplénicos calcificados.

Impresión:
Hallazgos tomográficos compatibles con silicosis complicada con fibrosis masiva progresiva. Necrosis y excavación de las masas silicóticas que si bien pueden ser secundarias a isquemia, sugieren descartar una TBC asociada.